Tomografía computada de tórax

Hallazgos:
Se cuenta con examen de Marzo del 2012 para comparar. Árbol tráqueo-bronquial principal permeable. Grandes vasos mediastínicos de trayecto y calibre normal. Pulmones bien insuflados, sin imágenes de condensación. Nódulo calcificado de aspecto benigno, en el segmento anterior del LSD, de 3 mm Nódulo triangular aplanado en el segmento medial del LM, de 7 mm, con aspecto de linfonodo intrapulmonar. No se observa derrame pleural. No se observa linfonodos mediastínicos aumentados de tamaño. Corazón de tamaño normal.

Impresión:
Pequeños nódulos pulmonares estables en tamaño, uno de ellos con aspecto de linfonodo intrapulmonar.